Hallazgos: Lesión nodular alargada del espacio prevascular en mediastino anterior, mide 12 x 28 mm, sin cambios. Árbol traqueo bronquial principal permeable. No se observan imágenes de condensación. Nódulo calcificado de 5 mm en el segmento posterior del lóbulo superior derecho de aspecto benigno, sin cambios (imagen 120). El nódulo del segmento basal posterior izquierdo, no presenta cambios (imagen 217). No han aparecido nódulos sospechosos mayores a 4 mm. Superficies pleurales y pericardio sin alteraciones. Corazón de tamaño normal. Grandes vasos mediastínicos de trayecto y calibre normales. Placas calcificadas de la aorta, coronarias e inicio de carótida común izquierda y tronco braquio cefálico derecho. Espondilosis de columna dorsal. Esqueleto torácico sin lesiones traumáticas ni infiltrativas evidentes. Hernias de Boschdalek con contenido adiposo, sin cambios.
Impresión: Nódulo en el mediastino anterior, que puede corresponder a lesión dependiente del timo, sin cambios. Ateromatosis aórtica y coronaria